Hallazgos:
Árbol tráqueo-bronquial principal permeable. Grandes vasos mediastínicos de trayecto y calibre normal. Placa calcificada en el arco aortico y en el tronco arterial braquiocefálico derecho. No se observa linfonodos mediastínicos aumentados de tamaño. Nódulo de 6 mm en el segmento apicoposterior del lobulo superior izquierdo. Nódulo de 5 mm en el segmento lingular inferior. Nódulo de 3 mm en el segmento basal posterior del lobulo inferior izquierdo. Nódulo de 2 mm en el segmento anterior del lobulo superior derecho. Tres nódulos de 2 mm de diámetro en el lobulo medio. No se observa derrame pleural. Corazón de tamaño normal.

Impresión:
Nódulos pulmonares de naturaleza indeterminada. Ateromatosis calcica aortica.